TC DE TÓRAX

HALLAZGOS:
Tráquea y bronquios principales permeables. No se observa foco de condensación pulmonar. No se observa nódulos sospechosos. Superficie pleural sin alteraciones. Pericardio fino. Grandes vasos mediastínicos de calibre normal. Como variante anatómica se observa arteria subclavia derecha aberrante. Corazón de tamaño normal. No se observa linfonodos mediastínicos aumentados de tamaño. No se observa lesiones óseas infiltrativas ni traumáticas evidentes.

IMPRESIÓN DIAGNÓSTICA:
Examen sin hallazgos de diseminación secundaria.